TC de tórax

Hallazgos:
Árbol traqueo-bronquial principal permeable. Pulmones adecuadamente insuflados, no se observa imágenes de condensación. Nódulo pequeño de 2 mm en segmento posterior del LSD (imagen 87), nódulo de 3 mm en segmento lingular (imagen 144) y nódulo de 3 mm en LII, sin cambios significativos respecto a estudio previo. No se observa derrame pleural. Pericardio sin alteraciones. Corazón de tamaño normal. Grandes vasos mediastínicos de trayecto y calibre normales. Origen de arteria vertebral izquierda en arco aórtico. Ateromatosis aortica y coronaria. Adenopatia paracardíaca derecha similar tamaño a examen anterior. No se observan linfonodos mediastínicos aumentados de tamaño. Esqueleto torácico sin lesiones traumáticas ni infiltrativas evidentes. Espondilosis dorsal. Nódulos tiroideos bilaterales. Reservorio de quimioterapia en región pectoral derecha con extremo distal en vena cava superior.

Impresión:
Nódulos pulmonares bilaterales, sin cambios significativos respecto a examen anterior. Adenopatía paracardíaca derecha, similar a estudio previo. Ateromatosis aortocoronaria.